INFORME DE TC DE TÓRAX
HALLAZGOS: Examen con leve artefacto de movimiento respiratorio hacia las bases. Se logra adecuada opacificación de la arteria pulmonar y sus ramas. No se observan defectos de llene categóricos en arteria pulmonar y ramas principales, sugerentes de trombos. Tronco de la arteria pulmonar de 28 mm de diámetro. Relación tronco de la arteria pulmonar / aorta menor de 1. Cámaras cardiacas de tamaño conservado, con relación VD/VI < 1. Prótesis valvular mitral. Aorta torácica de calibre del limite normal alto en segmento ascendente donde mide 40 mm. Ateromatosis parcialmente calcificada de la aorta y de Restante grandes vasos mediastínicos de trayecto de calibre normales. Vía aérea central permeable. No se identifican imágenes de condensación ni nódulos sospechosos. Atelectasias subsegmentarias bibasales. Pericardio fino, sin derrame. No se observa derrame pleural. No se identifican adenopatías mediastínicas. Esqueleto torácico sin lesiones destructivas evidentes Alambres de esternotomía en línea media, continuos.
IMPRESIÓN DIAGNÓSTICA: Examen sin signos de tromboembolismo pulmonar actual. Ateromatosis aórtica y de vasos supraaórticos.